Descripción de hallazgos: Árbol tráqueo-bronquial principal permeable. Grandes vasos mediastínicos de trayecto y calibre normal. Corazón de tamaño normal. No se observa linfonodos mediastínicos aumentados de tamaño. Pulmones bien insuflados, sin focos de condensación. Pequeños nódulos pulmonares completamente calcificados de aspecto benigno, de hasta 4 mm, en el segmento superior de ambos lobulos inferiores y en el segmento basal posterior del lobulo inferior izquierdo. Sin variaciones al comparar con examen previo. No se observan nuevos nodulos. Bula en el segmento lingular inferior, sin cambios. No se observa derrame pleural.
Impresión: Pequeños nódulos pulmonares calcificados benignos, sin cambios